DESCRIPCIÓN DE HALLAZGOS: Árbol tráqueo-bronquial principal permeable, con escasa secreción en el aspecto posterior de la tráquea. Opacidad de relleno alveolar de base pleural y periférico en el segmento anterior del lóbulo superior derecho asociado a un foco de vidrio esmerilado peribroncovascular. Atelectasia basal posterior derecha. Derrame pleural bilateral, de mayor cuantía a izquierda. Grandes vasos mediastínicos de trayecto y calibre normal. Tronco de arteria pulmonar mide 31 mm. No se observa linfonodos mediastínicos aumentados de tamaño. Corazón de tamaño normal. Esqueleto óseo sin evidencia de lesiones destructivas ni infiltrativas. Pequeños nódulos tiroideos bilaterales. Catéter venoso central con su extremo distal en aurícula derecha.
IMPRESIÓN: Foco de relleno alveolar mas vidrio esmerilado en el lóbulo superior derecho posiblemente de origen inflamatorio, por su ubicación periférica considerar como diagnóstico diferencial un infarto. Leve derrame pleural bilateral.